TC de tórax
Hallazgos: Tráquea y árbol bronquial principal permeables. Leve dilatación bronquial de predominio basal izquierdo. No se observan focos de condensación. Los nódulos pulmonares visualizados en estudios previos presentan un leve aumento de tamaño, con variaciones no mayores de 1 mm. El mayor mide actualmente 13 mm, ubicado en el segmento apicoposterior del lóbulo superior izquierdo (Imagen 165). Se ha hecho evidente un nódulo de 4 mm en el segmento basal posterior del lóbulo inferior izquierdo. Bandas atelectásicas en ambos lóbulos inferiores. No se observa derrame pleural ni neumotórax. Corazón de tamaño normal. Pericardio sin alteraciones. Grandes vasos mediastínicos de trayecto y calibre normal. El tronco de la arteria pulmonar mide 22 mm. Ateromatosis calcificada del arco aórtico y aorta descendente. Linfonodos mediastínicos de tamaño normal y sin cambios en relación a estudio previo. Nódulos tiroideos. Reservorio de quimioterapia con extremo distal del catéter en vena cava superior. Espondilosis dorsal. No se observan lesiones óseas de aspecto agresivo.
Impresión diagnóstica: Control de nódulos pulmonares, los cuales han aumentado levemente de tamaño respecto a estudio previo. Atelectasias en ambos lóbulos inferiores. Ateromatosis aórtica.